Tomografía computada de tórax
Descripción de hallazgos: Examen técnicamente adecuado, con buena opacificación de la arteria pulmonar y sus ramas. No se observan defectos de llene en el árbol arterial pulmonar compatibles con trombos. Tronco de la arteria pulmonar dilatado, mide 30 mm de diámetro. Dilatación de la aorta ascendente de 44 mm. Ateromatosis cálcica aórtica y de vasos supraaórticos. Cámaras cardiacas de tamaño aumentado en forma global, con relación VD/VI igual a 1. Dilatación auricular bilateral. Linfonodos mediastínicos levemente aumentados de tamaño. Pulmones con densidades reticulares periféricas, predominantemente en lóbulo medio e inferiores. Engrosamiento septal bibasal y vidrio esmerilado en la misma ubicación. Mosaico de perfusión en todos los lóbulos pulmonares. Pequeños nódulos centrolobulillares predominantemente en ambos lóbulos superiores. Espondilosis y discopatía degenerativa dorsal.
Impresión: Examen sin evidencia de tromboembolismo pulmonar. Signos de hipertensión pulmonar y edema intersticial pulmonar. Dilatación de la aorta ascendente.